TC DE TÓRAX
DESCRIPCIÓN DE HALLAZGOS: Vía aérea principal permeable, con secreciones en el lumen de la tráquea y bronquio fuente izquierdo. Signos de resección del lóbulo medio. Han aparecido varios nódulos pulmonares bilaterales de distribución al azar, de distintos tamaños, el mayor de ellos en el lóbulo inferior derecho en el segmento basal posterior, que mide 13 mm. Persiste atelectasia parcial y consolidación hipodensa del lóbulo inferior derecho sin cambios significativos. Enfisema centro - lobulillar difuso moderado, sin cambios. Derrame pleural derecho leve, de similar magnitud, con material hiperdenso en su interior, compatible con material quirúrgico. Corazón de tamaño normal. Calcificación coronaria Grandes vasos del mediastino de calibre normal. Ateromatosis aortica cálcica. No se observa adenopatías mediastínicas. No se observan lesiones óseas destructivas.
IMPRESIÓN DIAGNÓSTICA: Aparición de nódulos pulmonares bilaterales, compatibles con implantes secundarios. Resto del examen sin cambios significativos.